INFORME DE TC DE TÓRAX
HALLAZGOS: Árbol tráqueo-bronquial principal permeable. Atelectásia cicatricial del LSD con reemplazo del parénquima por múltiples bronquiectasias quísticas y varicosas. Bronquiectasias cilíndricas y varicosas en ambos pulmones, mayores en los lóbulos inferiores, asociadas a engrosamiento de las paredes bronquiales e impactación mucosa. En ambos campos pulmonares, predominantemente en pulmón izquierdo, se observa mosaico de perfusión, compatible con compromiso de la vía aérea pequeña. En el vértice del segmento apical posterior izquierdo, se observa lesión cicatricial. No se observa derrame pleural. No se observa linfonodos mediastínicos aumentados de tamaño. Grandes vasos mediastínicos de trayecto y calibre normal. Corazón de tamaño normal.
IMPRESIÓN DIAGNÓSTICA: Bronquiectasias bilaterales según lo descrito, estables con respecto a control anterior. Signos sugerentes de bronquiolitis constrictiva.